Tomografía computada de tórax

Antecedentes:
Artritis reumatoidea. Obs fibrosis pulmonar.

Descripción de hallazgos:
Tráquea y bronquios permeables, de calibre conservado. No se observan focos de condensación ni nódulos sospechosos. Leve reticulado periférico con respeto subpleural posterior bilateral, asociado a vidrio esmerilado, sin otras alteraciones. Aorta torácica y arteria pulmonar de calibre conservado. Placa calcificada en el territorio de la DA. Corazón de tamaño normal. No se observan adenopatías hiliares o mediastínicas. Estructura ósea sin lesiones destructivas o infiltrativas. Pequeño nódulo de mama derecha de 8 mm de contornos bien delimitados.

Impresión:
Signos de enfermedad pulmonar intersticial inicial. Pequeño nódulo mamario derecho.